Hallazgos: Árbol traqueo-bronquial permeable. Disminución de volumen de pulmón derecho, con cambios quirúrgicos de lobectomía media e inferior y aumento compensatorio de volumen pulmonar izquierdo. No se observa imágenes de condensación. Nódulo sólido de 2 mm (imagen 176) en segmento posterior de LSD. No se observa imágenes en vidrio esmerilado. Superficie pericárdica sin alteraciones. Corazón de tamaño normal. Leve derrame pleural derecho. Grandes vasos mediastínicos de calibre y trayecto normales. No se observa linfonodos mediastínicos aumentados de tamaño. Esqueleto torácico sin lesiones óseas traumáticas ni infiltrativas. Pequeña hernia supraumbilical con anillo de 30 mm, conteniendo tejido adiposo y asas intestinales, relacionada cicatriz quirúrgica. Nódulo omental epigástrico de 9 mm. No se visualiza el riñón derecho en los cortes valorables del abdomen. Pequeña calcificación de 2 mm en el seno renal izquierdo.
Impresión diagnóstica: Cambios postquirúrgicos de lobectomías media e inferior derecha. Leve derrame pleural derecho. Pequeño nódulo en el lóbulo superior derecho de naturaleza indeterminada. Nódulo omental epigástrico de naturaleza indeterminada. Nefrolitiasis izquierda no obstructiva.